TC de tórax

Descripción de hallazgos:
Árbol traqueo-bronquial principal permeable. No se observa focos de condensación. Patrón micronodular bilateral con predominio central y de los lóbulos superiores, con algunos de ubicación cisural y subpleural. Múltiples nódulos sólidos bilaterales, el mayor de ellos de hasta 5 mm, sin cambios respecto estudio previo. Superficies pleurales sin alteraciones. Mínimo derrame pericárdico. Corazón de tamaño normal. Ateromatosis coronaria Grandes vasos mediastínicos de calibre conservado. No se observan linfonodos mediastínicos mayores de 10 mm. En el esqueleto torácico no se observan lesiones óseas destructivas. Cambios degenerativos dorsolumbares.

Impresión:
Micronodulos y nódulos sólidos bilaterales en contexto de silicosis sin cambios significativos respecto a estudio previo. Resto sin cambios.